Antecedentes clínicos:
Obs complicación postquirúrgica. Ventilación mecánica. Se cuenta con tomografía de 14 mayor comparar.

Descripción de hallazgos:
Tubo de traqueostomía bien posicionado. Han disminuido las atelectasias basales. En la región superior del lóbulo inferior y posterior del lóbulo superior derecho se observan pequeñas opacidades nodulares centrolobulillares y peribronquiales de aspecto inflamatorio. No se han agregado focos de condensación. Derrame pleural marginal bilateral. Grandes vasos y corazón sin cambios. Vía venosa en vena cava superior. No se observan adenopatías hiliares o mediastínicas.

Impresión:
Disminución de la atelectasia basal. Signos de leve bronquiolitis en el lóbulo inferior y lóbulo superior derecho.